TC de tórax
Hallazgos: Examen técnicamente limitado por artefacto de movimiento especialmente en bases y contextura de la paciente, con opacificación suficiente de la arteria pulmonar hasta sus ramas segmentarias. En estas condiciones no se observan defectos de llene en el árbol arterial pulmonar evaluable compatibles con trombos. Tronco de arteria pulmonar mide 31 mm de diámetro. Cámaras cardíacas de tamaño conservado, con relación VD/VI menor a 1. Leve derrame pericárdico. Grandes vasos mediastínicos sin alteraciones. Placas ateromatosas calcificadas aórticas y en troncos supraaórticos. Adenopatías paratraqueal baja derecha de 16 mm, prevascular de 12 mm, epipericárdicas de 11 mm, cervicales bajas izquierdas de 11 mm. Árbol traqueo-bronquial principal permeable. Leve enfisema paraseptal y trazas de centroacinar. No se observan imágenes de condensación ni nódulos sospechosos de malignidad. Opacidades en vidrio esmerilado en el aspecto posterior de ambos campos pulmonares, de aspecto hipoventilatorio. Superficies pleurales sin alteraciones. Esqueleto torácico sin lesiones de aspecto agresivo. En las adquisiciones de abdomen superior se observa disminución de la densidad hepática y hernia incisional paramediana derecha.
Impresión: Sin evidencia de tromboembolismo pulmonar en ramas evaluables. Leve dilatación del tronco de la arteria pulmonar. Leve derrame pericárdico. Adenopatías cervicales bajas izquierdas y mediastínicas, de naturaleza indeterminada. Leve enfisema pulmonar. Ateromatosis aórtica y supraaórtica. Esteatosis hepática.